Informe de TC de tórax

Descripción de hallazgos:
Árbol tráqueo-bronquial principal permeable. Grandes vasos mediastínicos de trayecto y calibre normal. Pulmones bien insuflados. Se observan 2 pequeños nódulos subpleurales en LSD y LID, que impresionan de origen benigno. En la periferia de los LSD y lóbulo medio, se observan pequeñas areas de opacidad con forma de árbol en brote. Banda atelectásica basal posterior izquierda. No se observa derrame pleural. No se observa linfonodos mediastínicos aumentados de tamaño. Corazón de tamaño normal. Calcificaciones parietales aorticas y coronarias.

Impresión:
Pequeñas áreas en árbol en brote que pueden corresponder a focos de bronquiolitis infecciosa Calcificaciones parietales aorticas y coronarias.